TC de tórax
Hallazgos: Árbol tráqueo-bronquial principal permeable. Pulmones bien insuflados, sin sombras de condensación. Nódulo de 2mm en el segmento apicoposterior del lobulo superior izquierdo. Nódulo de 4mm en el segmento basal posterior del lobulo inferior izquierdo. No se observa derrame pleural. No se observa linfonodos mediastínicos aumentados de tamaño. Grandes vasos mediastínicos de trayecto y calibre normal. Como variante anatómica se observa una arteria subclavia derecha aberrante. Corazón de tamaño normal. Se observa engrosamiento parietal concéntrico del tercio inferior del esófago en una longitud de 8,8cm. Nódulo tiroideo izquierdo hipodenso de 8mm.
Impresión: Engrosamiento parietal esofágico. Pequeños nódulos pulmonares de naturaleza indeterminada. Nódulo tiroídeo izquierdo.